TOMOGRAFÍA COMPUTADA DE TÓRAX

HALLAZGOS:
Arbol traqueobronquial principal permeable. Engrosamiento peribronquial central bilateral, asociado a irregularidad de lumenes bronquiales. Aorta y grandes vasos mediastínicos de calibre y trayecto conservado, con numerosas placas de ateroma calcificado . Cámaras cardiacas de tamaño normal. Stent a nivel de la arteria descendente anterior. No se observan linfonodos mediastínicos aumentados de tamaño . Nódulo pulmonar sólido no calcificado de 2mm a nivel del segmento lateral del lóbulo medio derecho, sin variaciones. Nódulo pulmonar sólido no calcificado de 5mm subpleural a nivel de la unión de los segmentos basal anterior y lateral del lóbulo inferior derecho, sin variaciones No se observa derrame pleural ni neumotórax. Cálculo calcificado de aproximadamente 1 cm a nivel del bacinete vesicular.

IMPRESIÓN:
Dos nódulos pulmonares de aspecto indeterminado, estables en tamaño. El del lobulo inferior derecho adosado a la superficie pleural posiblemente corresponde a un linfonodo intrapulmonar. Ateromatosis cálcica de aorta y troncos supraaórticos. Colelitiasis.